TOMOGRAFÍA COMPUTADA DE TÓRAX
ANTECEDENTES: Sospecha de TEP y COVID. Se dispone de TC abdomen y pelvis del 21/02/2020.
DESCRIPCIÓN DE HALLAZGOS: Examen limitado por artefacto movimiento, en que condiciona se observa: Adecuada opacificación de la arteria pulmonar y sus ramas. No se observan defectos de llene en el árbol arterial pulmonar compatible con trombos. Tronco de la arteria pulmonar de 26 mm de diámetro. Cámaras cardíacas de tamaño conservado, con relación VD/VI < 1. Ateromatosis coronaria. Grandes vasos mediastínicos de calibre y trayecto normal. Placas ateromatosas calcificadas en el origen de la arteria subclavia izquierda y extensa ateromatosis del arco aórtico y aorta descendente, de predominio en su segmento abdominal con algunas placas vulnerables sin variación. Superficies pleurales y pericardio sin alteraciones. Árbol traqueo-bronquial principal permeable. No se identifican focos de condensación. Atelectasias subsegmentarias basales izquierdas. Linfonodos mediastínicos de tamaño normal. Espondilosis dorsal. Esqueleto torácico sin lesiones traumáticas ni aspecto agresivo Estabilidad en los dos nódulo suprarrenales izquierdos y quiste renales bilaterales .
IMPRESIÓN: Examen sin evidencia de tromboembolismo pulmonar ni de neumonía por COVID-19. Extensa ateromatosis aorto-coronaria sin variación. Estabilidad en los dos nódulos suprarrenales izquierdos y en los quistes renales bilaterales.